Informe de TC de tórax
Descripción de hallazgos: Vía aérea principal permeable. No se observa focos de condensación. Mínimo enfisema centrolobulillar en los lóbulos superiores. Área de opacidad en vidrio esmerilado central peribroncovascular en el lóbulo medio. Pequeño nódulo de 2 mm en el segmento basal posterior del lóbulo inferior izquierdo. No se observa derrame pleural. Grandes vasos mediastínicos de calibre y trayecto normales. Corazón de tamaño normal. Linfonodos mediastínicos e hiliares de tamaño normal. Tiroides levemente aumentada de tamaño, con algunas imágenes nodulares hipodensas bilaterales.
Impresión: Área focal en vidrio esmerilado en el lóbulo medio, inespecífica. Enfisema pulmonar leve. Bocio nodular.